Tomografía computada de tórax

Descripción de hallazgos:
Vía aérea central permeable. Bronquiectasias varicosas en lóbulo superior derecho, lóbulo medio y segmento basal anterior del LID. Espacios aéreos de paredes engrosadas en el segmento posterior del lóbulo superior derecho, comunicadas con la vía aérea, la mayor de ellas de 22 mm. Estas se asocian a nodulos centrolobulillares con morfología en arbol en brote. A izquierda de identifican dos nódulos el mayor de ellos se ubica en el segmento basal posterior midiendo 9 mm. tambien con aspecto de impactacion mucosa de via aerea pequeña. Leve cantidad de enfisema paraseptal bilateral de predominio en segmentos apicales. Banda atelectásica en el lóbulo medio. Grande vasos mediastínicos de calibre y trayecto normales. Ateromatosis calcificada de aorta torácica. No se aprecia derrame pericárdico. Adenopatía paratraqueal izquierda de 10mm de eje menor.

Impresión:
Bronquiectasias e imágenes de compromiso de la via aerea periferica. Los espacios aereos de paredes engrosadas pueden corresponder a bronquiectasias quísticas infectadas o a lesiones cavitadas. Considerar infección por Mycobacterias. Adenopatía paratraqueal izquierda. Leve enfisema paraseptal bilateral.